Hallazgos:
En el territorio vascular pulmonar no se observan defectos de llenado que sugieran tromboembolismo. El tronco de la arteria pulmonar mide 3.2 cm. La relación ventrículo derecho - ventrículo izquierdo es igual a 1. Dilatación del ventrículo izquierdo. Ateromatosis aórtica. No se observan linfonodos mediastínicos aumentados de tamaño. Tráquea y bronquios permeables. Derrame pleural bilateral asociado a condensación atelectásica de lóbulos inferiores. No se observan nódulos pulmonares. Leve engrosamiento de paredes bronquiales de las regiones centrales de ambos pulmones.

Impresión:
Examen negativo para tromboembolismo pulmonar. Cardiomegalia. Signos de hipertensión pulmonar y sobrecarga biventricular. Derrame pleural bilateral, asociado a condensación atelectásica.